Hallazgos: Examen técnicamente adecuado, con buena opacificación de la arteria pulmonar y sus ramas. No se observan defectos de llene en el árbol arterial pulmonar compatibles con trombos. Tronco de la arteria pulmonar de 27 mm de diámetro. Cámaras cardiacas de tamaño conservado, con relación VD/VI < 1. Sin derrame pericárdico. Grandes vasos mediastínicos sin alteraciones. No se observan linfonodos mediastínicos aumentados de tamaño. No identifico derrame pleural ni neumotórax. Árbol traqueo-bronquial principal permeable, con leve engrosamiento bronquial difuso. Pulmones adecuadamente insuflados, sin imágenes de condensación. Vía esmerilado el uso con patrón en mosaico de tipo vascular que puede reflejar enfermedad la vía aérea pequeña. Trazas de enfisema centroacinar. Tenues opacidades centrolobulillares en ápices pulmonares. No identifico nódulos sospechosos. Esqueleto torácico sin lesiones óseas de aspecto agresivo. Cambio degenerativo de la columna dorsal. Hernia hiatal con ascenso del fondo y parte del cuerpo gástrico. Clips metálicos en lecho vesicular.
Impresión: Examen sin evidencias de tromboembolismo pulmonar. Opacidad en vidrio esmerilado difuso con patrón en mosaico que puede reflejar enfermedad la vía aérea pequeña. Signos de bronquiolitis respiratoria. Trazas enfisema pulmonar. Correlacionar con antecedente de tabaquismo. Hernia hiatal.